Hallazgos:
Examen técnicamente adecuado, con buena opacificación de la arteria pulmonar y sus ramas. No se observan defectos de llene en el árbol arterial pulmonar compatibles con trombos. Tronco de la arteria pulmonar de 23 mm de diámetro. Cámaras cardiacas de tamaño conservado, con relación VD/VI < 1. Grandes vasos mediastínicos de calibre normal. Ateromatosis cálcica del arco aórtico.. Superficies pleurales y pericardio sin alteraciones. Árbol traqueo-bronquial principal permeable. Pulmones adecuadamente insuflados. Atelectasias subsegmentarias en ambos lóbulos inferiores, y língula, mayor a izquierda. No se observan imágenes de condensación ni nódulos sospechosos. Escaso enfisema de partes blandas de la pared torácica izquierda. Hemangiomas en los cuerpos vertebrales de C6, T4 y T10.

Impresión:
Examen sin evidencias de tromboembolismo pulmonar.. Ateromatosis aórtica.